Tomografía computada de tórax

Antecedentes:
Neoplasia tratada. Obs metástasis óseas.

Hallazgos:
Tráquea y bronquios permeables. Ascenso del hemidiafragma derecho. Atelectasia en el lóbulo medio y segmentos basales del lóbulo inferior derecho. Enfisema pulmonar de predominio centrolobulillar bilateral mayor en la regiones medias. Leve derrame pleural bilateral simétrico. No se observan nódulos pulmonares sospechosos. Aorta torácica de trayecto y calibre conservado. Arteria pulmonar de calibre normal. Placas de ateroma en la pared aórtica y en arterias coronarias. Corazón de tamaño normal. Ganglios mediastínicos paratraqueales levemente aumentados de tamaño, de hasta 10 mm. También se observan linfonodos hiliares bilaterales prominentes. No se observan adenopatías cervicales inferiores o axilares. Estructura ósea sin lesiones destructivas o infiltrativas.

Impresión:
Linfonodos paratraqueales e hiliares levemente aumentados de tamaño, inespecíficos. Enfisema pulmonar. Ascenso del hemidiafragma derecho. Atelectasia del lóbulo medio y basal del inferior derecho. Leve derrame pleural bilateral. Aterosclerosis aórtica y coronaria.